TC de tórax
Hallazgos: Se obtiene contraste adecuado de la arteria pulmonar y sus ramas. El tronco de la arteria pulmonar mide 2.4 cm de diámetro. No identifico defectos de llene sugerentes de trombo. Escasos fenómenos hipoventilatorios en el aspecto posterior de las bases pulmonares. No se observa neumotórax ni derrame pleural. Árbol traqueo bronquial permeable. Corazón de tamaño normal. Aorta elongada, de trayecto tortuoso, con abundantes placas calcificadas en sus paredes.. No se observa linfonodos mediastínicos aumentados de tamaño.
Impresión: Examen negativo para tromboembolismo pulmonar.